Hallazgos: Árbol traqueo-bronquial principal permeable, con engrosamiento difuso de las paredes bronquiales. La consolidación retráctil del lóbulo superior y parte del segmento superior del lóbulo inferior a izquierda mantiene similar extensión y compromiso obliterante bronquial y de las ramas vasculares pulmonares para el lóbulo superior izquierdo. Las opacidades en vidrio esmerilado mal definidas de distribución peribroncovascular bilaterales asociadas a algunos nódulos centrolobulillares y bronquiectasias aisladas, que predominan en lóbulo superior derecho, muestran similar extensión. Ha aparecido un foco de condensación masiforme central marginado por vidrio esmerilado que compromete los segmentos basales del lóbulo inferior izquierdo. Engrosamiento del intersticio axial bilateral. Ha disminuido el derrame pleural izquierdo, actualmente de leve cuantía, persistiendo el engrosamiento pleural liso con realce. Corazón de tamaño normal. Pericardio sin alteraciones El tronco de la arteria pulmonar así como el resto de los grandes vasos mediastínicos mantienen trayecto y calibre normales. Ateromatosis coronaria. Estenosis aproximada de 50% en el tercio proximal de la arteria subclavia izquierda previa al origen de la arteria vertebral, de aspecto ateromatoso. Leve disminución de tamaño de adenopatías mediastínicas paracardíacas izquierdas, paraesofágicas bilaterales e hiliares derechas. Esqueleto torácico sin lesiones destructivas ni infiltrativas evidentes. Hernia hiatal, sin cambios. Imagen quística renal izquierda de 25 mm, sin cambios.
Impresión: Aparición de un foco de condensación en el lóbulo inferior izquierdo, que puede ser de origen infeccioso o neoplásico. Leve derrame pleural izquierdo, de menor cuantía. Compromiso intersticial pulmonar bilateral, que pudiera corresponder a edema o linfangitis. Leve disminución de tamaño de algunas adenopatías hiliares y mediastínicas. Resto del estudio sin cambios significativos.